TC de tórax

Descripción de hallazgos:
Vía aérea principal permeable. No se observa focos de condensación ni nódulos pulmonares sospechosos. Pequeño nódulo de 2 mm en segmento basal lateral de un de líquido (imagen 86). Atelectasias subsegmentarias en la língula. No se observa derrame pleural. Engrosamiento pleural focal de 12 x 3,6 mm en el segmento superior del lóbulo inferior izquierdo. Grandes vasos mediastínicos de calibre normal. Corazón de tamaño normal. No se observa derrame pericárdico. No se observa nódulos en el mediastino. Linfonodos mediastínicos de tamaño normal. Secuelas de fracturas en segundo y tercer arcos costales anteriores derechos. Cálculos calcificados en el lumen vesicular.

Impresión diagnóstica:
Pequeño engrosamiento pleural focal izquierdo, inespecífico. Colelitiasis.